TC de tórax

Hallazgos:
Adecuado contraste de la arteria pulmonar. Defectos de llene centrales y dilatación que compromete la arteria pulmonar derecha, con extensión ramas segmentarias y subsegmentarias en todo los lóbulos y en la rama lobar inferior izquierda, también con extensión en sus ramas, compatibles con trombos. El tronco arteria pulmonar mide 24 mm. Corazón aumentado de tamaño, con dilatación de las cámaras derechas y un trombo intraventricular derecho que se extiende al infundíbulo. Leve cantidad de líquido pericárdico. Aorta torácica de calibre conservado. No se observa adenopatías mediastínicas. Leve dilatación de arterias bronquiales. Vía aérea principal permeable. Atelectasias segmentarias en lóbulo medio, língula y lóbulos inferiores. Derrame pleural laminar bilateral. Esqueleto torácico sin lesiones destructivas.

Impresión diagnóstica:
Tromboembolismo pulmonar bilateral, de aspecto agudo, con trombo intraventricular derecho y algunos signos tomográficos de sobrecarga ventricular derecha. Atelectasias bilaterales. Derrame pleural laminar bilateral. Leve derrame pericárdico.